Informe de TC de tórax
Antecedentes: Neoplasia renal izquierda operada año 2012. Resección costal derecha. Control. Se compara con tomografía del 11 de mayo de 2019.
Hallazgos: Vía aérea permeable. En el lóbulo inferior derecho se ha desarrollado una opacidad redondeada, periférica, con incurvación de estructuras broncovasculares y disminución de volumen, lo que se asocia a leve engrosamiento pleural y escasa cantidad de derrame pleural que impresiona corresponder a una atelectasia redonda. En el resto del parénquima no se observan nódulos sospechosos ni focos de condensación. Aorta de trayecto y calibre conservado. Arteria pulmonar de calibre normal. Corazón normal. Linfonodos hiliares y mediastínicos sin alteraciones. No se observan lesiones óseas destructivas. Resección parcial de la octava costilla derecha.
Impresión diagnóstica: Lesión nodular en el lóbulo inferior derecho compatible con atelectasia redonda. Mínimo derrame pleural derecho. Resección costal derecha.